Informe de TC de tórax

Antecedentes clínicos:
HIT infeccioso. Se compara con tomografía computada del 28/08/2019.

Descripción de hallazgos:
Árbol traqueobronquial principal permeable. Han aparecido numerosos nódulos pulmonares en todos los segmentos, de distribución aleatoria, entre 4 y 18 mm, el mayor ubicado en el segmento basal lateral del lóbulo inferior izquierdo (imagen 198), algunos de ellos presenta halo de atenuación en vidrio esmerilado. Atelectasia de los segmentos basales de lóbulo inferior derecho. Moderada cuantía de derrame pleural derecho, sin signos de complicación. Corazón de tamaño normal. No se identifica derrame pericárdico. Grandes vasos mediastínicos de trayecto y calibre normal. Adenopatías paratraqueales inferiores bilaterales, subaórticas, paracardiacas e hiliares bilaterales de hasta 18 mm, algunas de centro hipodenso. No se identifican lesiones óseas de aspecto agresivo. Tornillo humeral derecho. Reservorio subcutáneo torácico anterior derecho, con extremo de catéter en aurícula derecha.

Impresión:
Aparición de nódulos pulmonares bilaterales compatibles con implantes secundarios. Moderado derrame pleural derecho. Adenopatías mediastínicas e hiliares.